Descripción de hallazgos:
Árbol tráqueo-bronquial principal permeable. Grandes vasos mediastínicos de trayecto y calibre normal. Placas de calcio en la pared aórtica. Pulmones bien insuflados, sin sombras de condensación. Nódulo de 3 mm en el segmento anterior del LSD. Granuloma calcificado en el LII. No se observa derrame pleural. No se observa linfonodos mediastínicos aumentados de tamaño. Corazón de tamaño normal.

Impresión:
Pequeño nódulo pulmonar derecho de naturaleza indeterminada